TC DE TÓRAX

HALLAZGOS:
En la región tóraco-axilar izquierda, se observa un tumor ovalado de contornos lobulados, con densidad de partes blandas, de 7 x 5 cm de diámetro, que capta medio de contraste predominantemente en su periferia, en fase arterial y venosa. Está en contacto con los músculos dorsal ancho, serrato anterior, subescapular, redondo menor y pectoral menor, sin un claro plano de clivaje. Contacta también las tercera y cuarta costillas, sin observar interrupción de su cortical, lesiones líticas o fenómenos erosivos. Las arterias braquiocefálica, subclavia, axilar y braquial izquierdas se observan permeables, sin signos de trombosis o áreas de estenosis. El tumor recibe irrigación arterial de ramas de los tercios medio y distal de la arteria axilar. Las venas superficiales y profundas de la extremidad superior izquierda tampoco presentan alteraciones. Se identifican adenopatías axilares y supraclavicular izquierdas, de hasta 16 mm de diámetro.

IMPRESIÓN:
Tumor axilar izquierdo de aspecto neoplásico, asociado a adenopatías axilares y supraclaviular izquierdas, concordante con diagnóstico de referencia.